TC de tórax

Hallazgos:
Árbol tráqueo-bronquial principal permeable. Ascenso del hemidiafragma derecho. Atelectasia pasiva del lóbulo medio en la región inferior. Leve derrame pleural derecho, de menor cuantía que en examen del día 23 de Julio. Pequeños nódulos bilaterales menores de 3 mm sin cambios. Bandas atelectásicas basales izquierdas. Grandes vasos mediastínicos sin cambios. Aterosclerosis aórtica. Corazón de tamaño normal. No se observa linfonodos mediastínicos aumentados de tamaño. No se observan lesiones óseas destructivas.

Impresión diagnóstica:
Nódulos pulmonares sin variaciones. Derrame pleural derecho de menor cuantía.